TC de tórax
Descripción de hallazgos: Se logra adecuado contraste a nivel de arteria pulmonar y ramas segmentarias. No se observan defectos de llene sugerentes de trombos. Arteria pulmonar a nivel de la bifurcación de calibre normal, 22 mm. Cámaras cardiacas de tamaño normal, sin desviación de septo y con relación VD/VI menor a 1 Árbol tráqueo-bronquial principal permeable. Grandes vasos mediastínicos de trayecto y calibre normal. Aorta calcificada. Pulmones bien insuflados, sin imágenes de condensación ni nódulos. No se observa derrame pleural. No se observa linfonodos mediastínicos aumentados de tamaño. Engrosamiento pleural focal inespecifico en lóbulo inferior derecho, segmento superior. Hernia de Morgagni con contenido adiposo. Cambios degenerativos vertebrales.
Impresión diagnóstica: Examen negativo para tromboembolismo pulmonar. Hernia de Morgagni.